Tomografía computada de tórax

Descripción de hallazgos:
Árbol tráqueo-bronquial principal permeable. Grandes vasos mediastínicos de trayecto y calibre normal. Escasas placas calcificadas en las paredes del arco aórtico y origen de arteria subclavia izquierda. Atelectasia cicatricial del segmento basal medial del lóbulo inferior derecho, con agrupación y dilatacion de estructuras bronquiales. Numerosos nódulos pulmonares no mayores de 2 a 3 mm de diámetro, algunos calcificados. Finas imágenes lineales de aspecto residual en el lobulo inferior izquierdo. No se observa nódulos o masas en el ángulo cardiofrenico izquierdo, donde se observa solo cojinete adiposo epipericárdico. No se observa derrame pleural. No se observa linfonodos mediastínicos aumentados de tamaño. Corazón de tamaño normal.

Impresión:
Bronquiectasias y atelectasia cicatricial del segmento basal medial del lobulo inferior derecho. Micronodulos pulmonares bilaterales, posiblemente residuales.